INFORME DE TC DE TÓRAX

HALLAZGOS:
Árbol traqueo-bronquial principal permeable. Tenues opacidades en vidrio esmerilado bilaterales, en todos los lóbulos pulmonares, con distribución periférica y peribroncovascular. No han aparecido focos de condensación ni nódulos pulmonares. Superficies pleurales y pericardio sin alteraciones. Corazón de tamaño normal. Grandes vasos mediastínicos de calibre y trayecto normales. Calcificaciones en la arteria coronaria izquierda y placas de ateroma calcificadas aórticas. No se observa adenopatías. Esqueleto torácico sin lesiones de aspecto agresivo.

IMPRESIÓN:
Sin evidencia de diseminación de primario conocido. Vidrio esmerilado bilateral, que puede ser de origen inflamatorio, considerar Covid 19. Ateromatosis aortocoronaria.